Tomografía computada de tórax

Descripción de hallazgos:
Tráquea y bronquios principales permeables y de calibre normal. No se observan focos de condensación ni nódulos pulmonares. Superficies pleurales normales. Grandes vasos de configuración y calibre conservado. Ateromatosis aórtica y de arterias coronarias. No se observan defectos de llene en el territorio vascular pulmonar que sugieran TEP. Corazón de tamaño normal. No se observa linfonodos hiliares o mediastínicos aumentados de tamaño. Esófago distendido con líquido, de pared fina.

Impresión diagnóstica:
Examen sin hallazgos sugerentes de neoplasia intratorácica. Ateromatosis aórtica y de arterias coronarias.